Descripción de hallazgos:
Árbol tráqueo-bronquial principal permeable. Discreto engrosamiento de las paredes bronquiales bilaterales y algunos fenómenos de impactación mucosa en vía aérea periférica, especialmente en el segmento posterior del LSD. Campos pulmonares sin imágenes de condensación. Tres nódulos en el LSD de 2 y 4 mm (imágenes 36, 46 y 47). Se observa otro nódulo de 3 mm en el LSI (imagen 23) y otro de 2.2 mm en el LII (imagen 83). Persiste opacidad nodular en vidrio esmerilado poco definida en segmento superior del LID, de aproximadamente 12 mm, sin cambios significativos. En este estudio no es evidente el nódulo poligonal del LSI. Banda atelectásica en segmento superior del LID y língula. Grandes vasos mediastínicos de trayecto y calibre normal. No se observa linfonodos mediastínicos aumentados de tamaño. Superficies pleurales y mediastino sin alteraciones. No se observa derrame pleural. Corazón de tamaño normal. Calcificaciones coronarias. Esqueleto torácico sin evidencias de lesiones traumáticas o infiltrativas.

Impresión:
Opacidad nodular en vidrio esmerilado persistente en LID. Pequeños nódulos pulmonares bilaterales de naturaleza indeterminada. Algunos signos inflamatorios bronquiales. Ateromatosis coronaria.